Tomografía computada de tórax
Antecedentes: Control nódulo pulmonar. Se cuenta con informes de tomografías previas, último de 2017.
Hallazgos: Vía aérea principal permeable. No se observa focos de condensación ni nódulos pulmonares sospechosos. Banda atelectásica lingular. Superficie pleural lisa, sin derrame. Grandes vasos mediastínicos de calibre normal. Corazón de tamaño normal, no se observa derrame pericárdico. No se identifica adenopatías mediastínicas o hiliares. Esqueleto torácico sin lesiones de aspecto agresivo.
Impresión diagnóstica: Sin hallazgos patológicos.